Tomografía computada de tórax
Hallazgos: Dilatación del tronco de la arteria pulmonar, que mide 36 mm, y ha aumentado respecto a estudio previo. En el tercio distal de la arteria pulmonar derecha y extendiéndose hacia la arteria interlobar se identifica un defecto de llene parietal periférico, convexo hacia el lumen, formando ángulos obtusos con la pared del vaso, compatible con un trombo antiguo. Tortuosidad e irregularidad del cayado de la vena ácigos. El resto de los grandes vasos mediastínicos son de calibre y trayecto normales. Ateromatosis cálcica de la aorta y troncos supraaórticos. Tráquea y bronquios principales permeables, de calibre conservado. No se identifican áreas de condensación en el parénquima pulmonar ni nódulos sospechosos. Mínimas áreas de enfisema centrolobulillar en el lóbulo superior derecho. Opacidad focal en vidrio esmerilado en el segmento basal posterior del lóbulo inferior izquierdo, de naturaleza indeterminada. Atelectasias subsegmentarias bibasales. Cambios residuales pleuro-pulmonares apicales bilaterales. No se observa derrame pleural. Corazón de tamaño normal. Mínima cantidad de líquido pericárdico. No se identifican linfonodos mediastínicos aumentados de tamaño. Filtro de vena cava inferior. Esqueleto óseo torácico sin lesiones destructivas.
Impresión diagnóstica: Trombo de aspecto crónico en la arteria pulmonar derecha. Dilatación del tronco de la arteria pulmonar. Mínimo enfisema centrolobulillar. Ateromatosis cálcica de la aorta y troncos supraaórticos.